Hallazgos: Insuflación pulmonar adecuada. No se observa enfisema. Se identifican al menos 7 nódulos pulmonares no mayores de 5 mm de diámetro, uno de ellos completamente calcificado en el segmento anterior del lóbulo superior derecho. Las estructuras vasculares mediastínicas no presentan alteraciones. No se observan linfonodos mediastínicos aumentados de tamaño. Arbol traqueobroquial principal permeable.
Impresión diagnóstica: Pequeños nódulos pulmonares de naturaleza indeterminada. Nódulo calcificado de aspecto benigno.